Tomografía computada de tórax

Hallazgos:
Árbol traqueobronquial principal permeable. No se observan imágenes de condensación. Persisten nódulo adosado a cisura menor, de 7 mm, que corresponde probablemente a linfonodo y algunos nódulos periféricos menores a 3 mm, sin cambios. Superficie pleural y pericardio sin alteraciones. Grandes vasos mediastínicos de trayecto conservado. Leve ateromatosis cálcica parietal aórtica. Aumento de calibre del tronco de la arteria pulmonar hasta 31 mm, sin cambios. Corazón de tamaño normal. Calcificaciones coronarias. Linfonodos mediastínicos de tamaño normal. Algunos focos hipodensos en columna dorsal de aspecto no agresivo.

Impresión:
Pequeños nódulos bilaterales de aspecto inespecífico, sin cambios. Ateromatosis cálcica aorto coronaria.